TC DE TÓRAX
HALLAZGOS: Árbol tráqueo-bronquial principal permeable. Focos de relleno alveolar y opacidades en vidrio esmerilado peribroncovasculares, perihiliares y bilaterales asociados a engrosamiento del intersticio periférico. Foco de condensación basal izquierdo. Derrame pleural bilateral con componente cisural bilateral. Corazón aumentado de tamaño con crecimiento de ambas aurículas y principalmente del ventrículo izquierdo. Tronco pulmonar prominente mide hasta 31 mm. Aorta elongada con múltiples placas de ateroma, de predominio en el botón aórtico, hipodensas y calcificadas, sin estenosis significativa. Adenopatías preaórticas Nódulo tiroideo derecho hipodenso.
IMPRESIÓN DIAGNÓSTICA: Los hallazgos descritos en ambos campos pulmonares asociado al derrame pleural bilateral y cardiomegalia son sugerentes de edema pulmonar congestivo, parece menos probable origen inflamatorio. Foco de condensación basal izquierdo. Tronco pulmonar prominente que puede corresponder a hipertensión pulmonar.